Hallazgos: Árbol traqueo bronquial principal permeable. Disminución de volumen del pulmón derecho, con ascenso del hemidiafragma ipsilateral. Opacidades reticulares periféricas y peribroncovasculares, asociadas con bronquiectasias y bronquiolectasias por tracción y vidrio esmerilado, sin evidencias de panalización, con evidente progresión con respecto a examen previo. Los nódulos pulmonares mencionados en el examen previo, han aumentado levemente de tamaño, a modo de ejemplo, el nódulo del segmento anterior del lóbulo superior derecho mide 7 mm (anteriormente 4,6 mm). Corazón aumentado de tamaño. No se observa derrame pleural. Tronco de la arteria pulmonar de calibre conservado, mide 28 mm. Placas calcificadas aórticas y coronarias. Linfonodos mediastinicos de leve mayor tamaño, los paratraqueales derechos inferiores miden de hasta 15 mm. Esqueleto torácico sin evidencias de lesión ósea destructiva. Nódulo tiroideo derecho hipodenso sin cambios.
Impresión diagnóstica: Enfermedad pulmonar intersticial difusa fibrótica, con marcada progresión respecto a TC previa. Considerar dentro de las causas posibles un factor inflamatorio-infeccioso, o reagudización de su cuadro de base, entre otras. Nódulos pulmonares de leve mayor tamaño respecto a examen previo. Cardiomegalia. Ateromatosis calcificada aortocoronaria.